Tomografía computada de tórax
Hallazgos: Vía aérea principal permeable, discreta dilatación bronquial cilíndrica bibasal. No se observa focos de condensación. Pequeños nodulillos pulmonares de hasta 4 mm en segmentos apical y posterior del lóbulo superior derecho y en la língula, que no han variado. No han aparecido otros nódulos, tampoco derrame pleural. Secuelas de trombosis venosa braquiocefálica derecha, ya descrita en exámenes previos. Placas de ateroma calcificadas parietales en la aorta. Corazón de tamaño normal, no se observa derrame pericárdico, tampoco se observaron adenopatías. Sin lesiones óseas de carácter agresivo. Reservorio de quimioterapia subcutáneo pectoral derecho con extremo de catéter insinuado en aurícula derecha.
Impresión: Examen sin variaciones significativas.